TC DE TÓRAX

HALLAZGOS:
Vía aérea central permeable. Mínimo enfisema paraseptal de predominio en lóbulos superiores. Nódulos pulmonares parcialmente calcificados en lóbulo superior derecho aspecto residual, y asociado a adenopatías hiliares derechas y mediastínicas cálcicas. Silueta cardíaca de tamaño normal. No hay derrame pleural ni pericárdico. Las imagen de abdomen superior muestra parcialmente incluido un aneurisma de la aorta abdominal.

IMPRESIÓN:
Leve enfisema. Granulomas calcificados en lóbulo superior derecho, y ganglios calcificados hiliares y mediastínicos. Aneurisma de la aorta abdominal.